Informe de TC de tórax
Descripción de hallazgos: Arteria pulmonar adecuadamente contrastada, de calibre normal. Se observan defectos de llene centrales rodeados de medio de contraste en relación al segmento anterior del lóbulo superior izquierdo y segmentos superior e inferior de la língula. Pequeña área en vidrio esmerilado en la periferia del segmento anterior del lóbulo superior izquierdo, que podría corresponder a un pequeño infarto. Derrame pleural leve a izquierda, con atelectasias de segmentos basales. Derrame pleural derecho importante, con atelectasia completa del lóbulo inferior y del segmento posterior del lóbulo superior. Corazón de tamaño normal, relación VD/VI menor de 1. Aorta de calibre conservado, permeable. No se observan adenopatías mediastínicas ni hiliares. Neumotórax derecho mínimo.
Impresión diagnóstica: Tromboembolismo segmentario en segmento anterior del lóbulo superior izquierdo y língula. Derrame pleural bilateral, severo a derecha asociado a atelectasia completa del lóbulo inferior y parcial del superior.